Tomografía computada de tórax

Hallazgos:
Árbol traqueo bronquial principal permeable. No se observan imágenes de condensación. Opacidades subpleurales menores de 4 mm compatible con linfonodos intrapulmonares. Superficies pleurales y pericardio sin alteraciones. Corazón de tamaño normal. Imagen de stent en arteria coronaria DA. Grandes vasos mediastínicos de trayecto y calibre normal. No se observan linfonodos mediastínicos aumentados de tamaño.

Impresión diagnóstica:
Examen sin hallazgos de significado patológico actual.